Descripción de hallazgos: Traquea y bronquios principales permeables y de calibre normal. En el lóbulo superior derecho se observan dos pequeños nódulos de 3 mm. ubicados en el segmento anterior y posterior respectivamente. En el lóbulo medio se observa una opacidad nodular aplanada de 9 mm., dos nódulos de 2 y 4 mm. y un nódulo en situación inferior adyacente a la cisura de 1 cm. En el lóbulo inferior derecho se observan dos nódulos en el segmento posterior de 4 mm. En el pulmón izquierdo se visualizan dos nódulos en el segmento superior del lóbulo inferior de 3 y 4 mm. y un pequeño nódulo de 3 mm. en el segmento ápico posterior del lóbulo superior izquierdo. Grandes vasos de configuración y calibre normal. Ateromatosis aórtica de tronco, troncos supra aórticos y arterias coronarias. Corazón de tamaño normal. No se observa linfonodos hiliares o mediastínicos aumentados de tamaño. Glándulas suprarrenales sin alteración. Lesión focal hepática de 1,2 cm. de diámetro, hipodensa, que puede corresponder a un quiste.
Impresión: Nódulos pulmonares bilaterales, de aspecto tomográfica indeterminado, el mayor de ellos ubicado en el lóbulo medio de 10 mm. Se sugiere control. Ateromatosis aórtica y de arterias coronarias. Lesión focal hepática con aspecto de un quiste.